TOMOGRAFÍA COMPUTADA DE TÓRAX

HALLAZGOS:
Vía aérea principal permeable, con secreciones en el lumen de la tráquea. Leve engrosamiento difuso de las paredes bronquiales. Leve enfisema pulmonar paraseptal y moderado centrolobulillar. Pequeños focos de condensación mal definidos confluentes, con algunas densidades centrolobulillares en el lóbulo inferior derecho, mayores en los segmentos basales. No se observa derrame pleural ni nódulos de carácter sospechoso. Dilatación de la arteria pulmonar, mide 33 mm. Calcificaciones parietales aórticas y en el origen de los troncos supraaórticos. Corazón de tamaño normal, extensas calcificaciones en arterias coronarias, no se observa derrame pericárdico. Adenopatías paratraqueal inferior derecha y subcarinal de 12 mm. Sonda enteral avanzada a estómago. No se observa lesiones óseas de carácter agresivo. Hígado de contorno nodular y bordes romos, con aumento de tamaño del lóbulo izquierdo y del lóbulo caudado. Cálculos calcificados en el lumen vesicular.

IMPRESIÓN DIAGNÓSTICA:
Focos de condensación del lóbulo inferior derecho, compatibles con neumonía. Enfisema pulmonar. Adenopatías mediastínicas. Ateromatosis aortocoronaria. Dilatación de la arteria pulmonar. Colelitiasis. Cirrosis hepática.